Informe de TC de tórax
Antecedentes: Síndrome aórtico. Hallazgos; Aorta torácica permeable y de calibre normal en todos sus segmentos. No se observa hematoma intramural, engrosamientos parietales ni flap de disección. Orígenes de las arterias coronarias normales. Troncos supraaórticos permeables y de calibre normal en su origen. Tronco de la arteria pulmonar de calibre normal. Cámaras cardíacas de tamaño normal. No se observa derrame pericárdico. Linfonodos mediastínicos de tamaño normal. No se observa derrame pleural. Vía aérea principal permeable. No se observa focos de condensación ni nódulos pulmonares sospechosos. Esqueleto torácico sin lesiones destructivas.
Impresión: Sin hallazgos patológicos.